TC de tórax
Hallazgos: Árbol traqueo-bronquial principal permeable. Leve dilatación cilíndrica en los lóbulos inferiores. Pulmones adecuadamente insuflados, sin imágenes de condensación ni nódulos sospechosos. Quistes de aspecto enfisematoso. Superficies pleurales y pericardio sin alteraciones. Corazón de tamaño normal. Grandes vasos mediastínicos de trayecto y calibre normales. No se observan linfonodos mediastínicos aumentados de tamaño. Esqueleto torácico sin lesiones traumáticas ni infiltrativas evidentes.
Impresión: Sin hallazgos sugerentes de diseminación en el tórax Enfisema pulmonar.